Hallazgos:
Cambios quirúrgicos pulmonares derechos. Reservorio de quimioterapia pectoral derecho con extremo en aurícula derecha. Árbol traqueobronquial principal permeable. No se observa imágenes de condensación ni neumotórax. Derrame pleural derecho moderado y colección hemática pleural posterior basal derecha, de aspecto postquirúrgico. La mayoría los nódulos pulmonares izquierdos ha aumentado de tamaño, a modo de ejemplo: Ubicación Aumento Imagen Segmento apicoposterior de LSI 2 a 5 mm 80 Segmento superior de la língula (2) 3 a 6 mm 146 Segmento basal anteromedial del LII 7 a 12 mm 251 Segmento basal posterior del LII 12 a 21 mm 245 Ha aparecido un nódulo parcialmente calcificado de 4 mm en la língula (imagen 132). Pericardio sin alteraciones. Grandes vasos del mediastino permeables y de calibre conservado. Corazón de tamaño normal. No se observa adenopatías mediastínicas. Fractura del séptimo arco costal posterior derecho, no desplazada. No se observan lesiones óseas infiltrativas torácicas.

Impresión:
Aumento significativo en número y tamaño de nódulos pulmonares izquierdos.